TC de tórax
Hallazgos: Tubo traqueal bien situado. Tráquea y bronquios de calibre normal. Secreciones en bronquio para el lóbulo inferior izquierdo. Atelectasia y condensación del lóbulo inferior izquierdo. Leve condensación basal posterior derecha. No se observan nódulos pulmonares. Grandes vasos de configuración y calibre conservado. Placas calcificadas en aorta y arterias coronarias. Linfonodos mediastínicos normales. Vía venosa derecha con extremo en tronco venoso braquio cefálico. Vía venosa izquierda con extremo en vena yugular. Trombosis parcial de vena yugular rodeando el catéter. Leve derrame pleural izquierdo.
Impresión diagnóstica: Condensación y atelectasia del lóbulo inferior izquierdo, asociado a secreciones en el árbol bronquial. Leve condensación basal posterior derecha. Leve derrame pleural izquierdo. Trombosis venosa yugular izquierda parcial. Arterioesclerosis aórtica y de arterias coronarias.